TC DE TÓRAX
HALLAZGOS: Examen técnicamente regular, con buena opacificación de la arteria pulmonar y sus ramas principales pero insuficiente opacificación de las ramas periféricas. En estas condiciones, no se observa defectos de lleno en el árbol arterial pulmonar compatible con trombos. Tronco de la arteria pulmonar mide 29 mm de diámetro. Cámaras cardíacas de tamaño conservado, con relación VD/VI menor a 1. Calcificación en arteria coronaria DA. Grandes vasos mediastínicos sin alteraciones. No se observa linfonodos mediastínicos aumentados de tamaño. Superficies pleurales y pericardio sin alteraciones. Árbol traqueo-bronquial principal permeable. Algunas bronquiectasias cilíndricas en el lóbulo inferior izquierdo Pulmones sin imágenes de condensación ni nódulos sospechosos. Esqueleto torácico sin lesiones. Disminución difusa de la densidad hepática, compatible con esteatosis. Cálculos calcificados en el lumen vesicular. Nódulos exofítico en el riñón izquierdo, que pueden corresponder a quistes.
IMPRESIÓN: Examen sin evidencias de tromboembolismo pulmonar. Ateromatosis coronaria. Escasas bronquiectasias basales izquierdas. Colelitiasis.